Informe de TC de tórax
Hallazgos: Árbol tráqueo-bronquial principal permeable. Condensaciones en los lóbulos inferiores, mayor a derecha, lóbulo medio y língula, asociado a disminución de volumen. Leve derrame pleural derecho, sin imágenes nodulares ni realce pleural. Linfonodo subaórtico de 11 mm y linfonodos paracardiacos y paratraqueales inferiores derechos de hasta 9 mm. Grandes vasos mediastínicos de trayecto y calibre normal. Corazón de tamaño normal.
Impresión diagnóstica: Focos de condensación y atelectasia bibasales mayor a derecha, lóbulo medio y língula. Leve derrame pleural derecho. Linfonodos mediastínicos levemente aumentados de tamaño.